Informe de TC de tórax
Descripción de hallazgos: Examen técnicamente adecuado, con buena opacificación de la arteria pulmonar y sus ramas. Defectos de llene compatibles con trombos de aspecto agudo en la arteria lobar superior derecha, que se extiende hasta sus ramas segmentarias y en las ramas del segmento anterior del lóbulo superior izquierdo. Escasa opacificación de ramas segmentarias basales de los lóbulos inferiores. Tronco de la arteria pulmonar de 35 mm de diámetro. Cámaras cardíacas de tamaño conservado, con relación VD/ VI <1. Pericardio sin alteraciones. Árbol traqueo-bronquial principal permeable, con aplanamiento de la pared posterior traqueal, secundario a hipo ventilación. Múltiples nódulos sólidos pulmonares bilaterales conocidos, de tamaño poco comparable dado importante artefacto de movimiento.
Impresión diagnóstica: Foco de condensación periférico en el lóbulo inferior izquierdo. Atelectasia completa del lóbulo inferior derecho y de los segmentos basales del lóbulo inferior izquierdo. Derrame pleural bilateral de moderada - severa cuantía, de predominio derecho. No se observa linfonodos mediastínicos aumentados de tamaño. Esqueleto óseo torácico sin lesiones de aspecto agresivo. Impresión radiológica: Tromboembolismo pulmonar agudo bilateral de ramas lobares y segmentarias, sin signos de sobrecarga ventricular derecha. Signos de hipertensión pulmonar. Foco de condensación en el LII, que puede tener un origen inflamatorio - infeccioso, parece menos probable un infarto pulmonar dado aparente ausencia de trombo agudo en ese nivel. Nódulos pulmonares bilaterales metastásicos, algunos de mayor tamaño. Atelectasia completa del LID y parcial del LII. Derrame pleural bilateral moderado - severo, mayor a derecha.